Descripción de hallazgos: Árbol tráqueo bronquial principal permeable. No se observa foco de condensación. No se observan nódulos pulmonares mayores de 3 mm. Pequeño nódulo de 2 mm en segmento anterior del lóbulo superior derecho (imagen 94), inespecífico. Superficies pleurales y pericardio sin alteraciones. Corazón de tamaño normal. Grandes vasos mediastínicos de calibre y trayecto normales. No se observa linfonodos mediastínicos aumentados de tamaño. Esqueleto sin lesiones óseas infiltrativas evidentes.
Impresión: Examen sin evidencias de diseminación torácica.